TC de tórax
Hallazgos: Se logra adecuado contraste a nivel de arteria pulmonar y sus ramas segmentarias. No se identifican defectos de llene endoluminales compatibles con trombos. Arteria pulmonar de calibre normal, mide hasta 26 mm de diámetro máximo. La relación ventrículo derecho - ventrículo izquierdo es menor a 1 y no se observa desviación del tabique interventricular hacia la izquierda. Aorta toráxica, troncos arteriales supra aórticos y arteria pulmonar de calibre normales y permeables. Corazón de tamaño normal, sin derrame pericardico. Árbol tráqueo-bronquial principal de calibre normal y permeable. Enfisema centrolobulillar, de predominio en ambos vértices. Nódulo calcificado de 5mm, en el segmento lateral del LMD, benigno. No se observan focos de condensación. No hay derrame pleural ni neumotórax. No se observa linfonodos mediastínicos mayores a 10 mm. Calcificaciones parietales de aorta toráxica. En forma incidental se observa dilatación difusa del conducto de Wirsung, hasta 8mm, sin factor obstructivo evidente por este método.
Impresión diagnóstica: Examen negativo sin evidencias de tromboembolismo pulmonar actual. Enfisema pulmonar de predominio en ambos vértices. Dilatación del conducto de Wirsung.